Tomografía computada de tórax
Hallazgos: Árbol traqueo-bronquial principal permeable. Pulmones adecuadamente insuflados, sin imágenes de condensación ni nódulos sospechosos. Superficies pleurales y pericardio sin alteraciones. Corazón de tamaño normal. Grandes vasos mediastínicos de trayecto y calibre normales. No se observa linfonodos mediastínicos ni hiliares aumentados de tamaño. Lesión hipodensa redondeada en segmento posterior del cuerpo vertebral dorsal T6, mide 9 mm, de límites bien definidos.
Impresión diagnóstica: Pequeña lesión hipodensa vertebral dorsal, inespecífica, de aspecto no agresivo. Resto del examen sin hallazgos patológicos.